HALLAZGOS:
Árbol tráqueo bronquial principal permeable. No se observa focos de condensación. Nódulo pulmonar subpleural sólido (imagen 310) en el segmento basal posterior del lóbulo inferior derecho de mayor tamaño que en estudio previo, mide 7 mm y previamente medía 3 mm. Nódulo subpleural de 4 mm en el segmento superior del lóbulo inferior derecho sin cambios (imagen 167). Nódulo pulmonar del lóbulo medio (imagen 203) y del segmento anterior del lóbulo superior derecho (imagen 116), ambos de 3 mm, sin cambios. En el segmento basal lateral del lóbulo inferior izquierdo ha aparecido un nódulo de 2 mm (imagen 352). También han aparecido pequeños nódulos de 3 mm en segmento lateral del lóbulo medio (imagen 203) y en el segmento anterior de lóbulo superior derecho (imagen 176). Superficies pleurales y pericárdica sin alteraciones. Corazón de tamaño normal. Grandes vasos mediastínicos de calibre y trayecto conservado. Linfonodo paracardíaco derecho de 6 mm, sin cambios. No se observa linfonodos mediastínicos mayores de 10 mm en diámetro menor. Esqueleto torácico sin lesiones traumáticas ni destructivas evidentes.

IMPRESIÓN DIAGNÓSTICA:
Control de neoplasia renal izquierda operada, con nódulos pulmonares, uno de mayor tamaño en LID y aparición de otros pequeños nódulos bilaterales.